Hallazgos: Examen Limitado por hipoinsuflación pulmonar y artefactos de movimiento. Se obtuvo buena representación del tronco y las ramas de la arteria pulmonar. No se observan defectos de llenado sugerentes de trombo. El calibre del tronco de la arteria pulmonar alcanza 2.7 cm. La relación entre el diámetro del ventrículo derecho y el ventrículo es igual a 1. No se observa derrame pericárdico. Derrame pleural basal derecho asociado a pequeños focos de condensación atelectásico. Opacidades bilaterales en vidrio esmerilado que impresiona estar en el contexto de pulmones hipoinsuflados. Silueta cardíaca aumentada de tamaño sin observarse derrame pericárdico. El calibre de las arterias bronquiales se encuentra dentro de lo normal. No se observan linfonodos aumentados de tamaño mediastínicos.
Impresión: Examen negativo para TEP actual. Derrame pleural derecho asociado a pequeño foco de condensación atelectásico. Cardiomegalia.